Hallazgos: Árbol tráqueo bronquial principal permeable. Grandes vasos mediastínicos y sus principales ramas de calibre y trayecto conservado. Se observan algunas calcificaciones parietales a nivel del arco y válvula aórtica. No se observan linfonodos aumentados de tamaño a nivel mediastínico ni hiliar. Cámaras cardiacas de amplitud conservada. No se observa neumotórax ni derrame pleural. En relación a examen previo persisten múltiples nódulos pulmonares, sin variación significativa. Engrosamiento de la cisura mayor izquierda a nivel basal, presente también en examen previo.
Impresión: Examen sin cambios significativos en relación a tomografía computada de tórax previa.